Hallazgos:
Árbol traqueo-bronquial principal permeable. Pulmones sin imágenes de condensación ni nódulos sospechosos. Atelectasias subsegmentarias bibasales. No se identifica derrame pleural. Corazón de tamaño normal. No se observa derrame pericárdico. Grandes vasos mediastínicos del trayecto y calibre normales. Ateromatosis aórtica. No se observa linfonodos mediastínicos aumentado de tamaño. Esqueleto torácico sin lesiones traumáticas ni destructivas. Espondilosis dorsal multisegmentaria. Reservorio de quimioterapia en tercio superior del hemitórax derecho con extremo distal insinuado en aurícula derecha. Persiste nódulo hipodenso en el istmo tiroideo de 11 mm y un pequeño nódulo parcialmente calcificado en el lóbulo derecho, sin cambios.

Impresión:
Examen sin evidencia de diseminación intratorácica de su patología. Ateromatosis aórtica.